Informe de TC de tórax
Descripción de hallazgos: Vía aérea principal permeable. Extenso compromiso alveolar bilateral, caracterizado por focos de condensación periféricos en el lóbulo superior izquierdo, cavitacion en su espesor y múltiples áreas de relleno alveolar de distribución en parche y de predominio peri broncovascular, asociado a opacidades en vidrio esmerilado de similar distribución. Foco nodular cavitado de 9 mm en el segmento posterior del lóbulo superior derecho. Nódulo pulmonar de 6 mm en el segmento superior del lóbulo inferior derecho y de 4 mm en el segmento basal lateral del lóbulo inferior derecho. Leve engrosamiento septal pulmonar bilateral. No se observa derrame pleural ni neumotórax. Grandes vasos mediastínicos de trayecto conservado. El tronco de la arteria pulmonar mide 30 mm. Linfonodos mediastínicos de tamaño normal. Corazón de tamaño normal. Leve cantidad de líquido pericárdico. Prótesis mamarias.
Impresión diagnóstica: Extenso compromiso alveolar bilateral multifocal, asociado a masas cavitadas, según lo descrito. Entre las posibilidades diagnósticas considerar origen infeccioso, entre ellos hongos y micobacterias, v/s vasculitis. Signos de daño alveolar difuso.